INFORME DE TC DE TÓRAX
HALLAZGOS: Artefacto de movimiento, que limita la calidad estudio. Vía aérea central principal permeable. No observan neumotórax, ni focos de condensación o contusos pulmonares. Grandes vasos mediastínicos de calibre y trayecto normal. Calcificaciones parietales en aorta y vasos supraaórticos. Corazón de tamaño normal. Calcificaciones coronarias. No se aprecia derrame pleural ni pericárdico. Calcificación en superficie pleural mediastínica a izquierda. No se identifican adenopatías mediastínicas. Algunos linfonodos hiliares izquierdos calcificados. Imagen puntiforme con densidad metálica proyectada en la profundidad del plano de los músculos pectorales de la pared torácica izquierda. Fractura de rasgo transverso con discreta separación de los fragmentos óseos del primer arco costal anterior izquierdo. En segmento visibles de abdomen se aprecian divertículos colónicos y dilatación de la pelvis renal izquierda.
IMPRESIÓN DIAGNÓSTICA: Fractura del primer arco costal anterior izquierdo. Cuerpo extraño de densidad metálica en pared torácica anterior izquierda. Ateromatosis aortocoronaria y de vasos supraaórticos.